HALLAZGOS:
Artefacto por movimiento respiratorio hacia las bases, que disminuye la calidad de imagen. Vía aérea principal permeable. Focos de condensación y en vidrio esmerilado de distribución parcheada perihiliares, de predominio en lóbulos superiores. Derrame pleural bilateral moderado, con densidad de agua. Grandes vasos mediastínicos de calibre conservado. Calcificaciones parietales aórticas y en troncos supraaórticos. Corazón de tamaño conservado. No se observa derrame pericárdico. Calcificaciones en arterias coronarias. Linfonodos mediastínicos menores de 10 mm, algunos con calcificaciones. Tiroides pequeña, heterogénea, con pequeños nódulos hipodensos. Esqueleto torácico sin lesiones destructivas. Calcificaciones puntiformes en el plano cutáneo de la pared torácica anterior, inespecíficas. Pequeña hernia de la pared abdominal anterior y superior paramediana derecha, con contenido adiposo, con anillo de 13 mm, sin signos de complicación.

IMPRESIÓN:
Condensaciones multifocales, que pueden ser de origen infeccioso o corresponder a hemorragia alveolar. Moderado derrame pleural bilateral. Ateromatosis aortocoronaria.